TC DE TÓRAX

DESCRIPCIÓN DE HALLAZGOS:
Vía aérea principal permeable. Persiste relajación de la pared posterior de la tráquea superior. No se observa focos de condensación. Respecto a estudio previo han aparecido numerosos nódulos pulmonares sólidos bilaterales de entre 2 y 6 mm. No se observa derrame pleural ni neumotórax. Grandes vasos mediastínicos de trayecto y calibre normales. Corazón de tamaño normal. Linfonodos mediastínicos paratraqueales inferiores derechos aumentados de tamaño, hasta 20 mm. Pequeña hernia hiatal por deslizamiento.

IMPRESIÓN:
Nódulos pulmonares bilaterales sugerentes de implantes secundarios. Adenopatías mediastínicas paratraqueales inferiores derechas. Pequeña hernia hiatal por deslizamiento.